Tomografía computada de tórax

Hallazgos:
Tráquea y bronquios principales permeables. Enfisema pulmonar avanzado. Extenso foco de condensación y atelectasia del lóbulo inferior derecho. El lumen del bronquio lobar inferior derecho se observa parcialmente ocupado por secciones. Banda atelectásica basal izquierda. Derrame pleural derecho de leve a moderada cuantía. Derrame pleural izquierdo laminar. Dilatación de la aorta ascendente, arco y aorta descendente proximal (48 mm, 33 mm, 40 mm respectivamente). Numerosas placas calcificadas, comprometiendo aorta ascendente arco y aorta descendente. Silueta cardíaca discretamente aumentada tamaño. Pericardio fino. Calcificaciones en territorio de arteria coronaria.

Impresión diagnóstica:
Foco de condensación del lóbulo inferior derecho compatible con neumonía. . Derrame pleural bilateral. Enfisema pulmonar. Ateromatosis aortocoronaria. Dilatación de aorta ascendente arco y aorta descendente proximal